TC de tórax

Descripción de hallazgos:
Vía aérea principal permeable. Leve engrosamiento de paredes bronquiales en lóbulo superior derecho. No se observa foco de condensación. En el segmento basal lateral del lóbulo inferior derecho se observa un nódulo sólido de 6 mm (imagen 162). Vidrio esmerilado subpleural de predominio en lóbulos inferiores, sin bronquiectasias por tracción ni panal. Tenue mosaico de perfusión en el lóbulo superior derecho, inespecífico. No se observa derrame pleural. Corazón de tamaño normal. No se identifica derrame pericárdico. Grandes vasos mediastínicos de calibre y trayecto conservado. Calcificaciones parietales en aorta, vasos supraórticos y coronarios. No se observa linfonodos mediastínicos mayores a 10 mm. Hemangioma en cuerpo vertebral de L1. Esqueleto torácico sin lesiones traumáticas ni agresivas evidentes. En riñón izquierdo se observa lesión hipodensa, redondeada, de 60mm de diámetro, posiblemente quística. Algunos divertículos en colon descendente, sin signos de complicación. Cambios post quirúrgicos en mama izquierda.

Impresión diagnóstica:
Pequeño nódulo pulmonar del lóbulo inferior derecho, de naturaleza indeterminada. Signos sugerentes de enfermedad pulmonar difusa, con patrón indeterminado para UIP. Ateromatosis aortica, de vasos coronarios y troncos supraórticos.